Informe de TC de tórax

Descripción de hallazgos:
Árbol traqueo bronquial principal permeable. No se observan focos de condensación. Algunos nódulos pulmonares bilaterales, el mayor de 6 mm en el segmento basal posterior del lóbulo inferior derecho. No se observa derrame pleural ni neumotórax. Grandes vasos mediastínicos de trayecto y calibre normales. Calcificación de arterias coronarias. Corazón de tamaño normal. No se observa derrame pericárdico. Linfonodos mediastínicos de tamaño conservado. Fracturas costales izquierdas de aspecto antiguo.

Impresión:
Nódulos pulmonares bilaterales de naturaleza indeterminada. Ateromatosis coronaria.